TC de tórax

Descripción de hallazgos:
Examen técnicamente adecuado, con buena opacificación de la arteria pulmonar y sus ramas. Defectos de llene en el árbol arterial pulmonar para ramas subsegmentarias del lóbulo superior derecho, segmento medial del lóbulo medio y segmento superior y basales para el lóbulo inferior derecho. Tronco de la arteria pulmonar de 26 mm de diámetro. Cámaras cardiacas de tamaño conservado, con relación VD/VI < 1. Grandes vasos mediastínicos sin alteraciones. No se observan linfonodos mediastínicos ni hiliares mayores de 10 mm. Superficies pleurales sin alteraciones. Leve derrame pericárdico, sin cambios significativos. Árbol traqueo-bronquial principal permeable. No se identifican imágenes de condensación ni nódulos de carácter sospechoso. Atelectasias subsegmentarias en ambos lóbulos inferiores, lóbulo medio y língula. Esqueleto torácico sin lesiones traumáticas ni infiltrativas evidentes.

Impresión:
Tromboembolismo pulmonar de aspecto reciente, sin signos de sobrecarga ventricular. Leve derrame pericárdico, sin cambios.